TC DE TÓRAX

ANTECEDENTES:
Shock séptico de foco abdominal.

HALLAZGOS:
Vía aérea permeable. Derrame pleural bilateral leve a moderado sin signos de loculación. Atelectasia pasiva del parénquima pulmonar adyacente. No se observan nódulos mayores de 5 mm ni focos de condensación. Vía venosa izquierda en tronco venoso braquiocefálico derecho y vía venosa derecha en vena cava superior. Catéter de diálisis en vena cava superior. Trombo adherido a la pared de la vena cava inferior que se extiende a la aurícula derecha. Corazón de tamaño normal. En el territorio vascular pulmonar se observan defectos de llene compatibles con trombos en los troncos principales, arteria para el lóbulo inferior izquierdo y segmentarias en los lóbulos superiores. Arteria pulmonar de calibre conservado. Aorta de trayecto y calibre conservado. Linfonodos mediastínicos e hiliares de tamaño normal. Esófago de grosor conservado. Sonda enteral avanzada al lumen gástrico. Nódulos tiroideos de hasta 14 mm. Elastofibroma dorsal bilateral. Estructura ósea sin lesiones.

IMPRESIÓN:
Trombo de la vena cava superior que se extiende a la aurícula derecha. Tromboembolismo pulmonar sin signos sobrecarga derecha. Derrame pleural bilateral.